TC DE TÓRAX

HALLAZGOS:
Tráquea y bronquios permeables, de calibre normal. Pequeño foco de condensación en el segmento apical del lóbulo superior derecho. Bandas atelectásicas basales bilaterales. Leve enfisema centrolobulillar. Llama la atención la presencia de pequeños nódulos en la cisura mayor y menor y en la superficie pleural en relación al lóbulo superior derecho. Nódulo de 5 mm en el segmento anterior del lóbulo superior derecho. Defectos de llene en arterias para el segmento apical del lóbulo superior derecho y lineal para el segmento basal anterior del lóbulo inferior derecho, compatible con trombo embolismo. Aterosclerosis aórtica y coronaria. El tronco de la arteria pulmonar principal mide 25 mm. Corazón de tamaño normal. La relación ventrículo derecho/ventrículo izquierdo es menor 1. Linfonodos mediastínicos, hiliares y parietales normales.

IMPRESIÓN:
Hallazgos compatibles con tromboembolismo pulmonar y posible infarto en el lóbulo superior derecho. No hay signos de sobrecarga ventricular derecha. Leve derrame pleural bilateral. Pequeños nódulos pleurales derechos ¿linfonodos? ¿engrosamientos pleurales focales?